Informe de TC de tórax
Descripción de hallazgos: Árbol traqueo bronquial principal permeable. Leve ascenso del hemidiafragma derecho. Ausencia del lóbulo medio con fibrosis cicatricial y presencia de elementos de sutura en el pulmón derecho. No se observa nódulos de aspecto sospechoso. No se observa focos de condensación, derrame pleural ni neumotórax. Corazón de tamaño normal. Grandes vasos mediastínicos de trayecto y calibre conservado. Calcificaciones aisladas en el arco aórtico. No se observa linfonodos mediastínicos aumentados de tamaño. Esqueleto torácico sin evidencia de lesiones óseas traumáticas ni destructivas.
Impresión: Cambios quirúrgicos en el pulmón derecho.